Descripción de hallazgos:
Via aerea superior y bronquios principales permeables. Calibre conservado. Corazón de configuración normal. No se observa derrame pericardico. Ateromatosis aortica. Calcificaciones en el plano de la válvula aórtica y anillo mitral. No se visualizan adenopatias mediastinicas. Áreas de perfusión en mosaico en ambos pulmones. Opacidad nodular apical derecha de 16 mm. Atelectasias subsegmentarias bilaterales. No se evidencia derrame pleural.

Impresión:
Áreas de perfusión en mosaico en ambos pulmones sugerente de compromiso de vía aérea pequeña. Opacidad nodular apical derecha de naturaleza indeterminada. Controlar. Ateromatosis aortica. Calcificaciones en el plano de la válvula aórtica y anillo mitral.